TOMOGRAFÍA COMPUTADA DE TÓRAX

HALLAZGOS:
Árbol tráqueo-bronquial principal permeable. Grandes vasos mediastínicos de trayecto y calibre normal. Pulmones bien insuflados, sin imágenes de condensación ni nódulos. Imagen quistica subpleural de 7mm en el segmento apical del LSD No se observa derrame pleural. No se observa linfonodos mediastínicos aumentados de tamaño. Corazón de tamaño normal. Litiasis renal bilateral, la mayor de 4mm en el riñón izquierdo

IMPRESIÓN:
Litiasis renal bilateral